Tomografía computada de tórax
Hallazgos: Vía aérea central permeable. Focos de vidrio esmerilado periféricos en lóbulos superiores y pequeños focos de condensación apicales derechos. No identifico nódulos pulmonares. Derrame pleural bilateral de moderada cuantía sin signos de loculación ni alteración de las superficies pleurales, con atelectasias de gran parte de los lóbulos inferiores. Corazón de tamaño normal, sin derrame pericárdico. Grandes vasos mediastínicos de trayecto y calibre normal. Catéter venoso central de inserción periférica derecho con extremo distal en vena cava superior.. No identifico adenopatías. Múltiples colecciones líquidas (al menos 6) con realce periférico en el espesor de los músculos pectorales mayores y paravertebrales, comprometiendo origen de romboides mayores, erector de la columna izquierdos y las porciones visibles del psoas izquierdo. Las de mayor tamaño en pectoral mayor derecho parcialmente visualizada de 46 x 34 mm y otra en erector de la columna izquierdo de 119 x 24 x 32 mm. Edema difuso de las partes blandas de la pared torácica. Clips metálicos en partes blandas de la región axilar derecha.
Impresión: Pequeños focos de vidrio esmerilado en lóbulos superiores y de condensación en el lóbulo superior derecho, de aspecto inflamatorio - Infeccioso. Derrame pleural bilateral de moderada cuantía, sin signos de complicación. Múltiples colecciones líquidas musculares de la pared torácica.